TC de tórax

Hallazgos:
Examen técnicamente adecuado, con buena opacificación de la arteria pulmonar y sus ramas. Trombo en la arteria pulmonar izquierda que se extiende a la rama para el segmento anterior del lóbulo superior ipsilateral ocluyéndolo, ramas lingulares y basales del lóbulo inferior izquierdo. Pequeños trombos en segmento anterior del lóbulo superior derecho, lóbulo inferior derecho con extensión a las ramas basal anterior y lateral. Tronco de la arteria pulmonar de calibre normal, mide 27 mm a nivel de la bifurcación. El resto de los grandes vasos mediastínicos presentan calibre y trayecto normales. Cámaras cardiacas de tamaño conservado, con relación VD/VI < 1. Adenopatías paraaórtica e hiliar derecha de hasta 12 mm Superficies pleurales y pericardio sin alteraciones. Árbol traqueo-bronquial principal permeable. Foco de condensación en los segmentos anterior del lóbulo superior izquierdo y en língula, de localización periférica. Atelectasias subsegmentaria en língula y segmento basal anterior del lóbulo inferior derecho. No se identifican nódulos sospechosos. No se observan lesiones traumáticas ni destructivas en esqueleto torácico. Espondilosis dorsal.

Impresión diagnóstica:
Tromboembolismo pulmonar agudo multisegmentario, sin signos de sobrecarga ventricular derecha. Focos de condensación en el lóbulo superior izquierdo, sugerentes de infartos. Adenopatías paraaórticas hiliar derecha, inespecíficas.